TC de tórax
Hallazgos: Tráquea y bronquios permeables y de calibre conservado. Al comparar con tomografía previa ha regresado el derrame pleural y el foco de condensación del lóbulo inferior derecho. En este lóbulo se observan algunas bandas lineales de aspecto atelectásico. En el lado izquierdo ya no se observa derrame pleural. Persiste condensación subpleural en el segmento basal lateral y posterior izquierdo a la altura del seno costofrénico. Grandes vasos de calibre normal. Corazón de tamaño normal. Linfonodos mediastínicos menores de 10 mm. Linfonodos axilares bilaterales levemente aumentados de tamaño. Ambos han disminuido de tamaño al comparar con examen anterior.
Impresión: Regresión del derrame pleural y condensación en el lóbulo inferior derecho. Pequeña condensación en segmentos posteriores del lóbulo inferior izquierdo. Disminución de tamaño de linfonodos mediastínicos visibles en estudio anterior y de las adenopatías axilares.